Hallazgos:
Cambios post-quirúrgicos en el pulmón derecho. Árbol tráqueo-bronquial principal permeable. No se evidencia recidiva en el muñón. No se observa focos de condensación. Leve enfisema centrolobulillar y paraseptal de predominio apical. Opacidades reticulares bibasales más acentuadas a derecha, asociadas a bronquiectasias y bronquiolectasias por tracción. En el segmento anterior del LSI se observa una masa espiculada retráctil periférica de 47 x 34 mm aproximadamente (Imagen 88), de mayor tamaño que en examen previo (27 mm). En el segmento apicoposterior del LSI se observa otro nódulo sólido de 15 mm espiculado y con broncograma aéreo (Imagen 78). En el segmento lingular inferior un tercer nódulo sólido de 19 mm, espiculado, (imagen 191). En el segmento basal posterior del LII, se observa un cuarto nódulo sólido de 18 mm, espiculado (imagen 226) (previo 15 mm). En el segmento posterior del LSD se observa un nódulo sólido de 9 mm, espiculado (imagen 79). Todas las lesiones antes descritas han aumentado significativamente de tamaño respecto a examen previo. Superficies pleurales y pericardio sin alteraciones. Corazón de tamaño normal. Grandes vasos mediastínicos de calibre y trayecto conservado, con ateromatosis aorto-coronaria. Dilatación de arterias bronquiales derechas hasta 3 mm. No se observa linfonodos mediastínicos mayores de 10 mm. Esqueleto torácico sin lesiones traumáticas ni infiltrativas evidentes. Catéter de quimioterapia con reservorio en la región supraclavicular izquierda, con extremo distal proyectado en la vena innominada izquierda.

Impresión:
Masa pulmonar izquierda espiculada y nódulos pulmonares bilaterales de aspecto neoplásico, de mayor tamaño que en examen previo. Enfisema pulmonar. Signos de enfermedad pulmonar difusa con fibrosis. Ateromatosis aorto-coronaria.